TC de tórax
Hallazgos: Árbol traqueo-bronquial principal permeable. No se observan imágenes de condensación. Atelectasia subsegmentaria basal izquierda, sin cambios. Nódulo poligonal adyacente a la cisura mayor derecha, sin cambios. No se observan nódulos sospechosos. Superficies pleurales y pericardio sin alteraciones. Corazón de tamaño normal. Grandes vasos del mediastino de trayecto y calibre conservado. Ateromatosis aorto-coronaria sin cambios. No se observan linfonodos mediastínicos aumentados de tamaño. Cambios degenerativos en columna dorsal, sin lesiones destructivas. Reservorio de quimioterapia derecho, sin cambios. Leve ascenso del hemidiafragma izquierdo.
Impresión: Examen sin evidencias de diseminación intratorácica.